Informe de TC de tórax
Antecedentes clínicos: Cáncer de mama en seguimiento.
Hallazgos: No se observa focos de condensación ni nódulos pulmonares sospechosos. Opacidades en banda y en vidrio esmerilado pulmonares subpleurales en el lóbulo superior izquierdo, de aspecto residual de tratamiento. Vía aérea principal permeable. No se observa derrame pleural. Grandes vasos mediastínicos permeables y de calibre normal. Corazón de tamaño normal, sin derrame pericárdico. No se observa adenopatías. Expansor mamario izquierdo. Sin lesiones óseas destructivas.
Impresión diagnóstica: Sin evidencia de diseminación torácica.